TC DE TÓRAX

DESCRIPCIÓN DE HALLAZGOS:
Árbol traqueo-bronquial principal permeable. Atelectasias subsegmentarias en LM, língula y LID. No se observa imágenes de condensación ni nódulos sospechosos. Derrame pleural derecho de moderada cuantía. Aorta ascendente dilatada. Pequeñas calcificaciones en el plano valvular. Istmo con disminución de calibre relativo (18 mm), con calcificaciones en su pared. . Material lineal denso en venas subclavia y braquiocefálica izquierdas. Arteria pulmonar de calibre normal Corazón de tamaño aumentado. Calcificaciones coronarias. Stents en ADA, CD y arteria circunfleja izquierda. Electrodos epicárdicos. No se observa adenopatías mediastínicas ni hiliares. Esternotomía media con alambres de cerclaje continuos. La quinta y sexta asa de alambre contacta la pared libre del VD. Secuelas de fractura en arcos costales izquierdos 8 y 9. Elemento lineal de alta densidad de 22 mm en el aspecto medial de la primera porción duodenal, en la grasa mesentérica.

IMPRESIÓN:
Derrame pleural derecho moderado. Cardiomegalia. Dilatación aorta ascendente. Ateromatosis aorto-coronaria .